Informe de TC de tórax
Hallazgos: Estudio limitado por artefacto de movimiento. En este contexto no identifico defectos de llene en el tronco de la de pulmonar ni en ramas principales derecha e izquierda, sugerentes de, pulmonar. Tampoco se identifican en las ramas segmentarias valorables. Corazón de tamaño normal, con adecuada relación de las cámaras ventriculares. Tronco de la arteria pulmonar de calibre normal, mide 25 mm. Tráquea y bronquios principales permeables. Se ha retirado el tubo traqueal. Menor Insuflación pulmonar. Persiste el moderado derrame pleural a derecha con contornos convexos en el lóbulo superior, que ha disminuido levemente. Derrame pleural laminar a izquierda. Atelectasia casi total del lóbulo inferior derecho. Bandas atelectásicas en la base pulmonar izquierda y en el lóbulo medio que han aumentado. Persistencia de los focos parchados bilaterales en vidrio esmerilado y algunos de relleno periféricos en lóbulos superiores. No se identifica derrame pericárdico. Sonda de alimentación con extremo distal en abdomen. La magnitud del aplastamiento del cuerpo vertebral de T7 no ha variado significativamente, observando aumento de las partes blandas adyacentes. Resto del esqueleto torácico sin cambios. Catéter central derecho con extremo distal en atrio derecho.
Impresión: Estudio angiográfico limitado, en este contexto no identifico signos de tromboembolismo pulmonar en las ramas arteriales valorables. Persistencia de los focos de relleno y vidrio esmerilado bilaterales. Derrame pleural derecho moderado de menor cuantía y con algunos signos de loculación. Derrame pleural laminar izquierdo.